Informe de TC de tórax

Hallazgos:
Árbol traqueo-bronquial principal permeable. Bronquiectasias, reticulo y bandas atelectásicas en lóbulo inferior derecho de predominio en el segmento superior, con leve vidrio esmerilado asociado. No se observan imágenes de condensación. Nódulo sólido de 6 mm en el lóbulo medio (imagen 127). Superficies pleurales y pericardio sin alteraciones. Corazón de tamaño normal. Grandes vasos mediastínicos de trayecto y calibre normales. Adenopatías mediastínicas paratraqueales derechas, subcarinales e hiliares derechas de hasta 26 mm de diámetro mayor. Esqueleto torácico sin lesiones traumáticas ni infiltrativas evidentes. Bocio

Impresión:
Bronquiectasias y cambios de aspecto cicatricial del lóbulo inferior derecho, asociado a leve vidrio esmerilado que podría estar en contexto de un cuadro inflamatorio-infeccioso. Adenopatías mediastínicas. Nódulo sólido pulmonar derecho. Bocio